Hallazgos:
Vía aérea principal permeable. No se observa focos de condensación ni nódulos pulmonares. Superficie pleural lisa, no se observa derrame. Grandes vasos mediastínicos permeables y de calibre normal. Escaso tejido tímico en el mediastino anterior. Corazón de tamaño normal, no se observa derrame pericárdico. No se observaron adenopatías ni lesiones óseas de aspecto agresivo. Sobre la escotadura esternal, entre los músculos esternocleidomastoideo derecho y pretiroideos derechos pero en íntimo contacto con estos, desplazando hacia anterior del músculo esternocleidomastoideo, se observa se observa una masa hipovascular homogénea de aproximadamente 31 x 21 x 28 mm, parcialmente delimitada, ovalada, de leve mayor densidad que en los músculos adyacentes, sin áreas quísticas ni calcificaciones, presenta discretos cambios inflamatorios del tejido circundante. Pequeñas imágenes nodulares posteriores al extremo proximal de la clavícula derecha de hasta 8 mm en el eje menor, pudieran corresponder a linfonodos.

Impresión:
Masa intermuscular supraesternal derecha, de naturaleza indeterminada, que se sugiere caracterizar con RM contrastada.